TC DE TÓRAX

DESCRIPCIÓN DE HALLAZGOS:
Árbol traqueo-bronquial principal permeable. Persisten sin cambios los nódulos sólidos de 3 y 2 mm conocidos del lóbulo medio desde 2018. No han aparecido otros nódulos. No se identifican focos de condensación. Superficies pleurales y pericardio sin alteraciones. Corazón de tamaño normal. Grandes vasos mediastínicos de trayecto y calibre conservado. No se observa linfonodos mediastínicos aumentados de tamaño. Esqueleto óseo torácico sin lesiones de aspecto agresivo. Reservorio de quimioterapia con extremo de catéter insinuado en aurícula derecha. Cambios quirúrgicos de esófago - entero anastomosis, sin masas adyacentes, levemente herniada al tórax.

IMPRESIÓN:
Sin evidencia de diseminación torácica.